Tomografía computada de tórax
Hallazgos: Vía aérea principal permeable. No se observa focos de condensación ni nódulos sospechosos. Opacidades centrolobulillares en vidrio esmerilado bilaterales, de predominio periférico, algunas de estas con morfología en “árbol en brote”, particularmente en los segmentos basales posteriores de los lóbulos inferiores y en el lóbulo superior derecho. Bandas atelectásicas bilaterales. No se identifica derrame pleural. Corazón de tamaño normal. No se observa derrame pericárdico. Grandes vasos mediastínicos de trayecto y calibre normales. No se observan linfonodos mayores de 10 mm. Esqueleto torácico sin lesiones infiltrativas ni traumáticas evidentes Hígado de densidad disminuida de forma difusa. Nefrolitiasis derecha de 4 mm. Divertículos colónicos, sin signos complicación.
Impresión: Opacidades en vidrio esmerilado de origen indeterminado, con algunos signos de enfermedad de la vía aérea pequeña, que pueden estar en el contexto inflamatorio-infeccioso. Esteatosis hepática. Nefrolitiasis derecha. Divertículos colónicos no complicados.